TC de tórax
Hallazgos: Árbol tráqueo-bronquial principal permeable. Grandes vasos mediastínicos de trayecto y calibre normal. Pulmones bien insuflados, sin imágenes de condensación. Nódulo sólido de 4 mm en el segmento apicoposterior del LSI. Nódulo sólido de 3mm adosado a la cisura mayor izquierda, compatible con linfonodo intrapulmonar. No se observa derrame pleural. No se observa linfonodos mediastínicos aumentados de tamaño. Corazón de tamaño normal.
Impresión diagnóstica: Pequeño nodulo pulmonar de naturaleza indeterminada. Por el tamaño del nódulo y la edad de la paciente lo más probable es que corresponda a un nódulo benigno.